Informe de TC de tórax

Hallazgos:
Contraste adecuado de la arteria pulmonar y sus ramas. No se observan defectos de llene en arterias pulmonares compatibles con trombos. Tronco de la arteria pulmonar de calibre normal, mide 27 mm. de diámetro. Cámaras cardíacas de tamaño conservado con relación VD/VI menor a 1, ambos en rango normal. Restantes grandes vasos mediastínicos de trayecto y calibre normales. No se observan linfonodos mediastínicos aumentados de tamaño. Árbol tráqueo bronquial principal permeable. Bandas atelectásicas subsegmentarias basales izquierdas. Condensación en segmentos basales del lóbulo inferior derecho. Derrame pleural derecho laminar . Presencia de stent biliar con imágenes de aerobilia.

Impresión:
Examen sin evidencias de tromboembolismo pulmonar. Condensación de los segmentos basales del lóbulo inferior derecho y bandas atelectásicas subsegmentarias basales izquierdas.